TC de tórax

Hallazgos:
Árbol traqueo-bronquial principal permeable. Traqueocele posterolateral superior derecho. Cambios postquirúrgicos de lobectomía superior derecha. Pulmones sin imágenes de condensación. Pequeño nódulo calcificado de 2 mm en el segmento superior de LID, benigno y sin cambios. No han aparecido otros nódulos. Pericardio sin alteraciones. No se observa derrame pleural Corazón de tamaño normal. El tronco arteria pulmonar mide 30 mm, de similar magnitud que en estudio previo. Resto de los grandes vasos mediastínicos de calibre y trayecto normales. Ateromatosis calcificada aortocoronaria y de troncos supraaórticos. No se observa linfonodos mediastínicos ni hiliares aumentados de tamaño. Pequeño nódulo sólido suprarrenal izquierdo de 12 mm, sin cambios. Esqueleto torácico sin lesiones destructivas infiltrativas evidentes. Alambres de esternotomía continuos. Fracturas antiguas de arcos costales derechos. Hernia hiatal con contenido adiposo, sin cambios. Cálculo en grupo caliciliar superior izquierdo de 2 mm, sin hidronefrosis. Nódulo hipodenso renal derecho en el polo inferior de 23 mm, de aspecto quístico.

Impresión diagnóstica:
Signos de lobectomía superior derecha. Leve dilatación del tronco de arteria pulmonar, de similar magnitud. Pequeño nódulo suprarrenal izquierdo sin variaciones en tamaño. Resto sin cambios.